Informe de TC de tórax

Descripción de hallazgos:
Tráquea y bronquios principales permeables, de calibre normal, con algunas secreciones en el lumen. Sin condensación, nódulos ni neumotórax. Trazas de enfisema pulmonar centrolobulillar. Derrame pleural bilateral moderado a izquierda y leve a derecha, con densidad de agua, que determina atelectasias de los segmentos basales de los lóbulos inferiores. Adenopatía paratraqueal derecha de 14 mm y otras adenopatías paraaórticas derechas, paraesofágicas, retrocrurales derechas y en el ligamento pulmonar a derecha de hasta 21 mm. Corazón de tamaño normal. Sin derrame pericárdico. Grandes vasos mediastínicos de trayecto y calibre normal. Placas de ateroma parietales calcificadas en aorta. Esqueleto torácico sin lesiones infiltrativas ni traumáticas evidentes. Cambios degenerativos de la columna vertebral. Calcificación del ligamento longitudinal anterior. Aumento difuso de tamaño de la glándula tiroides.

Impresión diagnóstica:
Derrame pleural bilateral. Adenopatías mediastínicas. Ateromatosis aortica. Bocio difuso.